INFORME DE TC DE TÓRAX

HALLAZGOS:
Árbol traqueobronquial principal permeable. Se observan varios nódulos inespecíficos de menos de 5 mm en ambos campos pulmonares. Adenopatías mediastínicas paratraqueales, y adenopatías en hilio pulmonar derecho. Ganglios calcificados en axila izquierda. En mediastino posterior se observan adenopatías paraaórticas no confluentes. Estructura ósea conservada.

IMPRESIÓN DIAGNÓSTICA:
Adenopatías mediastínicas y en hilio pulmonar derecho. Nódulos pulmonares indeterminados.